Informe de TC de tórax
Hallazgos: Traquea y bronquios principales permeables. Adecuada opacificación de la arteria pulmonar, la que es de calibre normal a nivel de su tronco principal. Defectos de llene en arteria pulmonar derecha principal con extensión a ramas del segmento anterior del lóbulo superior, el lóbulo medio y segmentos basales del inferior derechos. A izquierda no se observa defectos de llene evidentes hasta el nivel segmentario. Campos pulmonares bien expandidos. Bandas atelectásicas bibasales. Nódulos pulmonares de 5mm en lóbulo superior derecho. No se observa derrame pleural. Corazón de tamaño normal. No hay derrame pericardico. Relación VD/VI menor a 1.
Impresión: Tromboembolismo pulmonar de rama principal y ramas multisegmentarias derechas, sin signos tomográficos de hipertensión pulmonar ni sobrecarga ventricular derecha actual. Nódulo pulmonar de aspecto inespecífico.